Descripción de hallazgos:
Árbol traqueo bronquial principal permeable. Enfisema centrolobulillar y paraseptal en lóbulos superiores sin cambios. Opacidades reticulares periféricas bilaterales de similares características que en estudio previo. No se identifican focos de condensación ni nódulos mayores de 4 mm. Granulomas calcificados sin cambios. Superficies pleurales y pericardio sin alteraciones. Corazón y grandes vasos mediastínicos de trayecto normal. Dilatación de raíz aórtica y aorta ascendente sin cambios. No se observan linfonodos mediastínicos aumentados de tamaño. Esqueleto óseo torácico sin lesiones traumáticas ni infiltrativas evidentes.

Impresión:
Examen sin cambios significativos.